Tomografía computada de tórax
Hallazgos: Árbol traqueo-bronquial principal permeable con engrosamiento bronquial bilateral. No se observan imágenes de condensación. Persiste banda atelectásica retráctil del lóbulo medio de aspecto secuelar, su componente pseudonodular ha disminuido de tamaño de 13 a 9 mm. Nódulos sólidos bilaterales, sin cambios significativos en número ni tamaño respecto a estudio previo. Bandas atelectásicas de aspecto cicatricial, sin cambios. Superficies pleurales y pericardio sin alteraciones. Corazón de tamaño normal. Grandes vasos mediastínicos de trayecto y calibre normal. Adenopatías mediastínicas e hiliar derecha sin cambios significativos, mayor de ellas de 18 mm en el eje menor. Leves cambios degenerativos de la columna dorsal. Fracturas de aspecto antiguo de algunos arcos costales izquierdos, sin cambios. No se observan otras lesiones óseas traumáticas ni destructivas a nivel torácico.
Impresión: Nódulos pulmonares estables. Adenopatías hiliares y mediastínicas sin cambios significativos.